Informe de TC de tórax
Hallazgos: Tráquea y bronquios principales permeables. Grandes vasos permeables y de calibre conservado. Extenso compromiso difuso del parénquima pulmonar caracterizado por nódulos distribuidos al azar de similar cantidad y tamaño que en examen previo, todos menores de 10 mm. Las lesiones del lóbulo inferior izquierdo no presentan variaciones. Cambios post pleurodesis en el pulmón izquierdo con dos lóculos, uno en el ápice del pulmón izquierdo y otro en la base del mismo pulmón, ambos de similar tamaño y densidad que en examen previo. No se observan linfonodos mediastínicos mayores de 10 mm. Corazón de tamaño normal, sin derrame pericárdico. Reservorio de quimioterapia en hemitórax izquierdo con catéter cuyo extremo distal persiste en la vena braquiocefálica izquierda sin signos de complicación.
Impresión: Control Ca pulmonar, con extenso compromiso difuso, sin cambios significativos respecto a examen previo. Pleurodesis izquierda con lóculos secundarios, de igual tamaño y densidad respecto a examen previo.